TC de tórax
Hallazgos: Árbol traqueo-bronquial principal permeable. No se observan focos de condensación. Pequeño nódulo de 3 mm en segmento posterior de lóbulo superior derecho, sin cambios (imagen 137). No ha aparecido nódulos sospechosos. Engrosamiento septal liso y bronquial bilateral. Corazón aumentado de tamaño, a expensas de ambas aurículas. No se observa derrame pericárdico. Calcificación de arterias coronarias. Tronco de la arteria pulmonar de 35 mm. El resto de los grandes vasos mediastínicos de calibre conservado. Extensa ateromatosis calcificada aórtica y de vasos supraaórticos. Derrame pleural bilateral, de leve-moderada cuantía, mayor a derecha. No se observan linfonodos mediastínicos aumentados de tamaño. Linfonodo subcarinal calcificado. En el esqueleto torácico no se observan lesiones óseas destructivas. Cambios degenerativos dorsales.
Impresión diagnóstica: Signos de congestión pulmonar. Cardiomegalia. Derrame pleural bilateral de leve - Moderada cuantía. Dilatación del tronco de la arteria pulmonar, sugerente de hipertensión pulmonar. Ateromatosis aórtica, coronaria y de vasos supraaórticos.